TOMOGRAFÍA COMPUTADA DE TÓRAX

HALLAZGOS:
Vía aérea principal permeable. Cambios quirúrgicos en el lóbulo superior izquierdo. Leve enfisema pulmonar paraseptal y centrolobulillar. No se observa focos de condensación ni nódulos pulmonares sospechosos. Grandes vasos mediastínicos de calibre normal, calcificaciones en el origen de la arteria subclavia izquierda y en aorta descendente. Malformaciones broncovasculares derechas compatibles con síndrome venolobar, ya descritas en exámenes previos. No se observa derrame pleural ni pericárdico. Corazón de tamaño normal. Sin lesiones óseas de carácter agresivo.